Hallazgos: Tráquea y bronquios principales permeables. Se identifican algunas secreciones en el lumen de la tráquea y en la vía aérea distal. No se identifica imágenes de condensación. Las opacidades nodulares irregulares del segmento apicoposterior de LSI, conocidas, no presentan cambios significativos, determinado retracción pleuroparenquimatosa y leve dilatación bronquiolar vecina. Opacidad nodular peribroncovascular periférica en el segmento apical del lóbulo superior derecho, se identifica de menor tamaño y densidad, actualmente mide 6 mm y en estudio previo media 15 mm (imagen 122). Pequeños nódulos menores de 3 mm en relación a la vía aérea distal bilaterales, algunas calcificadas, sin cambios. Moderado enfisema pulmonar centrolobulillar y leve enfisema paraseptal, sin cambios significativos. Corazón de tamaño normal. Leve derrame pericárdico de similar cuantía en estudio previo. Grandes vasos mediastínicos de calibre y trayecto conservados. Placas ateromatosas parcialmente calcificadas en el arco aórtico, aorta descendente y en el origen de vasos supraaórticos. Dilatación de las arterias bronquiales hasta 3 mm sin cambios. No se observa linfonodos mediastínicos aumentados de tamaño. Esqueleto torácico sin lesiones óseas traumáticas o destructivas. Reservorio de quimioterapia con catéter yugular derecho con extremo distal en vena cava superior.
Impresión: Examen sin evidencia de metástasis de primario conocido. Resolución de la opacidad pulmonar focal del lóbulo superior derecho. Cambios secuelares pulmonares bilaterales. Enfisema pulmonar moderado. Ateromatosis aórtica. Dilatación de arterias bronquiales. Leve derrame pericárdico, sin cambios.